TOMOGRAFÍA COMPUTADA DE TÓRAX

DESCRIPCIÓN DE HALLAZGOS:
Engrosamiento parietal de aspecto nodular del esófago proximal y de la hipofaringe de un segmento aproximado de 72 mm de longitud y 41 mm de diámetro mayor que determina estenosis del lumen esofágico, sin evidencia de clara presencia de gas extraluminal ni cambios inflamatorios circundantes. Arbol traqueobronquial principal permeable. Pulmones adecuadamente insuflados, sin imágenes de condensación. Bandas atelectásicas en lóbulo medio. No se observa nódulos pulmonares mayores de 5 mm. No se observa derrame pleural ni pericárdico. Grandes vasos mediastínicos de calibre y trayecto normales. Ateromatosis cálcica aórtica. Corazón de tamaño normal. No se observan linfonodos mediastínicos ni hiliares aumentados de tamaño. Nódulo tiroideo izquierdo heterogéneo de 15 mm, sin cambios.

IMPRESIÓN:
Engrosamiento parietal de aspecto neoplásico de la hipofaringe-esófago proximal, sin signos tomográficos de mediastinitis. Nódulo tiroideo, sin cambios. Ateromatosis cálcica aórtica.